Descripción de hallazgos:
Árbol tráqueo-bronquial principal permeable. Pulmones bien insuflados, sin imágenes de condensación. Nódulo de 5 mm en segmento anterior el LSD. No se observa derrame pleural. No se observa linfonodos mediastínicos aumentados de tamaño. Grandes vasos mediastínicos de trayecto y calibre normal. Corazón de tamaño normal.

Impresión diagnóstica:
Nódulo pulmonar derecho de naturaleza indeterminada.